DESCRIPCIÓN DE HALLAZGOS: Vía aérea principal permeable. No se observa focos de condensación. Engrosamiento septal y del intersticio axial bilateral asociado a algunas opacidades en vidrio esmerilado. No se observa nódulos pulmonares sospechosos. Derrame pleural derecho moderado e izquierdo laminar. Grandes vasos mediastínicos permeables y de calibre normal, con placas de ateroma parcialmente calcificadas aórticas. Corazón de tamaño normal. No se observa derrame pericárdico. Linfonodos mediastínicos de tamaño normal. Signos de edema del tejido adiposo subcutáneo en pared toracoabdominal. Venas colaterales en el tercio inferior de la pared torácica anterior. Esqueleto torácico sin lesiones destructivas.
IMPRESIÓN DIAGNÓSTICA: Derrame pleural derecho moderado y laminar izquierdo. Signos de edema intersticial. Ateromatosis aórtica.